Informe de TC de tórax

Descripción de hallazgos:
Traque y bronquios permeables, de calibre normal. Leve engrosamiento bronquial bilateral. Zonas de disminución de la atenuación del parénquima pulmonar, con aspecto de obstrucción de la vía aérea distal. No se observan focos de condensación o nódulos sospechosos. Grandes vasos de trayecto y calibre conservado. Placas de ateroma calcificadas en el callado aórtico, aorta descendente y escasas en aorta ascendente. Calcificaciones en arterias coronarias. Corazón aumentado de tamaño. Linfonodos hiliares y mediastínicos normales.

Impresión diagnóstica:
Arterioesclerosis aórtica y coronaria. Patrón de la atenuación sugerente de cambios obstructivos de la vía aérea distal.